Tomografía computada de tórax
Descripción de hallazgos: Árbol tráqueo-bronquial principal permeable. Grandes vasos mediastínicos de trayecto y calibre normal. Pulmones bien insuflados.Nódulo calcificado de 7 mm en segmento medial de lóbulo medio. Nódulo de 8 mm en segmento superior del LII, con un tenue halo en vidrio esmerilado No se observa derrame pleural. No se observa linfonodos mediastínicos aumentados de tamaño. Corazón de tamaño normal.
Impresión: Nódulo de naturaleza benigna en Lóbulo medio. Nódulo de naturaleza indeterminada en LII. Puede corresponder a una lesion inflamatoria infecciosa. Se sugiere control precoz para ver evolución.